Informe de TC de tórax

Hallazgos:
Árbol traqueo-bronquial principal permeable. Nódulos de 2 y 3 mm en lóbulo inferior izquierdo sin cambios con respecto a estudio previo (img 124 y 133). Parénquima pulmonar de estructura normal. No se observan focos de condensación. Superficies pleurales y pericardio sin alteraciones. Esófago dilatado. Corazón de tamaño normal. Grandes vasos mediastínicos de trayecto y calibre normales. El tronco de la arteria pulmonar mide 22 mm. Aorta ascendente 30 mm y Aorta descendente 25 mm. No se observan linfonodos mediastínicos aumentados de tamaño. Pequeña hernia hiatal. Esqueleto torácico sin lesiones.

Impresión:
Nódulos pulmonares indeterminados, estables.